Descripción de hallazgos:
Árbol tráqueo-bronquial principal permeable. Persisten los múltiples nódulos pulmonares sólidos bilaterales, estables respecto a examen previo. No han aparecido nuevos nódulos. No se observa imágenes de condensación. Corazón de tamaño normal. Calcificaciones en arterias coronarias. Grandes vasos mediastínicos de trayecto y calibre normales. Ateromatosis calcificada en la aorta. Superficies pleurales y pericárdicas normales. No se observa linfonodos mayores de 10 mm de diámetro en el mediastino. Espondilosis dorsal, resto del esqueleto torácico sin lesiones infiltrativas ni destructivas. Reservorio de quimioterapia en región pectoral derecha, con extremo distal del catéter en aurícula derecha.

Impresión diagnóstica:
Nódulos pulmonares sólidos bilaterales estables. Ateromatosis aortocoronaria.